Hallazgos: Árbol traqueo-bronquial principal permeable. Se observa múltiples bronquiectasias por tracción y engrosamiento septal mayor hacia las bases, con mayor compromiso subpleural. Foco en vidrio esmerilado superior del lóbulo izquierdo alguna opacidad nodulares en el segmento apical posterior del superior del lóbulo medio. Algunas áreas de hiperinsuflación bilaterales que da un patrón en mosaico. Corazón de tamaño aumentado. Grandes vasos mediastínicos de trayecto y calibre normales, con algunas placas ateromatosas aórticas y de troncos supraaórticos. No se observan linfonodos mediastínicos aumentados de tamaño. Lesión mixta dependiente de la plataforma inferior de T10.
Impresión: Los hallazgos descritos pudiera estar en contexto de una enfermedad pulmonar intersticial fibrosante, asociado a foco en vidrio esmerilado inferior izquierdo, opacidad nodular derechas y patrón en mosaico, Se sugiere revaluar una vez resuelto el cuadro agudo. Lesión mixta de el cuerpo vertebral de T10 que puede estar en contexto de un implante secundario como primera posibilidad, correlacionar con la historia clínica y controlar. Ateromatosis aórtica.